Tomografía computada de tórax

Descripción de hallazgos:
Examen técnicamente adecuado, con buena opacificación de la arteria pulmonar y sus ramas. Defectos de llene para las ramas arteriales de la língula y del segmento basal anteromedial del lóbulo inferior izquierdo, compatibles con trombos. Tronco de la arteria pulmonar de 30 mm de diámetro. Cámaras cardiacas de tamaño conservado, con relación VD/VI > 1. Pericardio sin alteraciones. Grandes vasos mediastínicos de trayecto normales. Ateromatosis calcificada del arco aórtico y aorta descendente. No se observan linfonodos mediastínicos aumentados de tamaño. Severo derrame pleural derecho, con atelectasia secundaria del hemitórax derecho y desplazamiento de estructuras mediastínicas hacia la izquierda. Árbol traqueo-bronquial principal permeable. Calcificaciones de las paredes de los bronquios principales. No se identifican focos de condensación en el hemitórax izquierdo. Esqueleto torácico sin lesiones traumáticas.

Impresión:
Tromboembolismo pulmonar agudo para ramas de la língula y segmentos del lóbulo inferior izquierdo. Aumento del calibre de la arteria pulmonar que puede estar en contexto de hipertensión pulmonar. Severo derrame pleural derecho asociado a atelectasia del pulmón ipsilateral. Ateromatosis cálcica aórtica.